Tomografía computada de tórax

Hallazgos:
Vía aérea principal permeable. No se observa focos de condensación. Algunas opacidades en banda periféricas en lóbulo medio y lóbulo inferior derecho, posiblemente residuales.. Nódulos pulmonares bilaterales de distintos tamaños, en número mayor a 10, que varían entre 2 y 7 mm, el mayor en el segmento medial del lóbulo medio. No se observa derrame pleural. Finas calcificaciones pleurales en el lóbulo inferior derecho. Grandes vasos del mediastino permeables y de calibre conservado. Placas de ateroma parcialmente calcificadas parietales aórticas. Leve aumento de tamaño en VD. Calcificaciones coronarias. No se observa derrame pericárdico. Linfonodos mediastínicos de tamaño normal. Esqueleto torácico sin lesiones infiltrativas. Secuelas de fracturas costales anteriores y posteriores derechas.

Impresión:
Nódulos pulmonares bilaterales que puede corresponder a implantes secundarios. Ateromatosis aortocoronaria. Leve dilatación ventricular derecha.